Hallazgos: Adquisición en espiración y artefacto por movimiento respiratorio, que limita la calidad del estudio. Vía aérea central permeable. Foco de condensación que compromete gran parte del lóbulo inferior derecho, presenta densidad heterogénea, con varias áreas líquidas en su espesor, se asocia a ocupación del bronquio lobar y bronquios segmentarios por secreciones. Engrosamiento septal liso en el pulmón derecho, especialmente en lóbulo inferior. Enfisema centrolobulillar confluente. Leve derrame pleural derecho, que se distribuye hacia superior, con contornos convexos y realce homogéneo de la pleura. No se observa neumotórax. No hay derrame pleural izquierdo. Pericardio sin alteraciones. Corazón de tamaño algo aumentado a expensas de la aurícula izquierda. Adelgazamiento parietal e imagen lineal subendocárdica hipodensa septoapical en el VI. Defecto de llene intraauricular izquierdo adosado al septo, de 21 mm. Grandes vasos mediastínicos de trayecto y calibre normales. Placas de ateroma parcialmente calcificadas del arco aórtico, la aorta descendente, los vasos supraaórticos y de las arterias coronarias. Adenopatías paratraqueales superiores derechas, paratraqueales inferiores bilaterales, subaórticas, hiliares derechas y un conglomerado subcarinal que mide 47 x 34 x 50 mm, también heterogénea con algunas áreas hipodensas. Imagen quística en el mediastino posterior izquierda, por detrás del esófago y de la arteria pulmonar izquierda, contacta el cuerpo vertebral y la aorta descendente, presenta densidad homogénea, sin paredes ni nódulos, tampoco alteraciones del tejido circundante, mide aproximadamente 32 x 29 mm. Esqueleto torácico sin lesiones agresivas. espondilosis multisegmentaria. Nódulos tiroideos bilaterales hipodensos en mayor izquierda de 13 mm. Colelitiasis.
Impresión diagnóstica: Condensación abscedada del lóbulo inferior derecho. Leve derrame pleural derecho complicado. Adenopatías mediastínicas e hiliares derechas. Nódulo intrauricular izquierdo que puede corresponder a trombo. Secuela de infarto septoapical del VI. Ateromatosis aortocoronaria. Lesión quística mediastínica posterior, posiblemente quiste de duplicación congénito. Enfisema pulmonar. Nódulos tiroideos. Colelitiasis.